Informe de TC de tórax
Hallazgos: Vía aérea principal permeable. Focos de vidrio esmerilado bilaterales, de morfología redondeada, que comprometen los lóbulos superior izquierdo e inferiores y presentan distribución predominantemente periférica. No se observan focos de condensación, derrame pleural ni neumotórax. Corazón de tamaño normal, sin derrame pericárdico. Grandes vasos mediastínicos de calibre normal. No se observan adenopatías. No se identifican lesiones óseas traumáticas ni de aspecto agresivo. Esteatosis hepática.
Impresión: Compromiso pulmonar bilateral, con patrón altamente sugerente de COVID-19. Esteatosis hepática.